Hallazgos: Se obtuvo adecuada representación del territorio arterial pulmonar con la inyección de contraste endovenoso. No se demostró defectos que sugieran presencia de tromboembolismo. Corazón de tamaño normal, sin dilatación de ventrículo derecho. Aorta torácica de calibre normal. Tráquea y bronquios principales permeables, parénquima pulmonares de volumen y arquitectura normal, sin evidencia de compromiso intersticial, finas bandas atelectásicas en la base izquierda sin significado patológico. Leve engrosamiento no calcificado del pericardio.
Impresión: Leve engrosamiento del pericardio. No hay evidencias de tromboembolismo pulmonar ni de enfermedad pulmonar difusa.